TC DE TÓRAX

Antecedentes clínicos de Ca vesical invasor en etapificación. Se dispone de TC previo de abdomen y pelvis del 19 de julio del 2018. Hallazgos. Tráquea y bronquios principales de calibre normal, permeable. Secreciones traqueales. Atelectasia cicatricial global del LII. Hiperinsuflación compensatoria del lóbulo superior ipsilateral, con áreas de atrapamiento aéreo y vasos disminuidos en calibre y número. Pequeños granulomas calcificados pulmonar bilaterales. No se identifican lesiones nodulares pulmonares. Corazón de tamaño normal. Arteria pulmonar de calibre conservado. Aorta y arteria pulmonar de calibre y trayecto normales. Tronco vasculares supraaórticos con placas de ateroma en segmentos proximales. No se identifican adenopatías mediastínicas. Tejido con densidad de partes blandas supraclavicular izquierda de 30 x 20 mm. entre la arteria subclavia y arteria carótida, con pequeñas calcificaciones en su espesor. Se identifican algunas estructuras vasculares arteriales en su espesor no desplazadas. Lesión ósea lítica de patrón moteado en cuerpo vertebral de T9 que determina irregularidad en plataformas vertebrales. Lesión ósea en 10ª arco costal izquierdo que determina destrucción cortical. Duplicación de arco costal izquierdo como variante. Menor calibre de tronco celíaco y a nivel de pilares diafragmáticos sin dilatación postestenótica que corresponde a síndrome del ligamento arcuato medio.

IMPRESIÓN:
Lesiones óseas en la décima costilla izquierda, cuerpo vertebral de T9 no visibles en TC previo. Tejido de partes blandas supra clavícula izquierdo cuya naturaleza no es posible precisar. Atelectasia cicatricial del lóbulo inferior izquierdo. Leve ateromatosis aórtica y de troncos vasculares supraaórticos.